Tomografía computada de tórax

Descripción de hallazgos:
Árbol tráqueo-bronquial principal permeable, con secreción en pared posterior de traquea distal que se moviliza con tos. Grandes vasos mediastínicos de trayecto y calibre normal. Pulmones bien insuflados, sin sombras de condensación. Enfisema paraseptal y centrolobulillar de predominio en vértices. Dos nódulos planos en lóbulo medio de hasta 6 mm, un nódulo en lobulo superior derecho de 2mm y un nódulo de 2 mm en segmento anterior lóbulo superior izquierdo. Imágenes lineales densas en ambas bases pulmonares, lóbulo medio y língula, de aspecto cicatricial. No se observa derrame pleural. No se observa linfonodos mediastínicos aumentados de tamaño. Corazón de tamaño normal.

Impresión:
Enfisema pulmonar moderado, de predominio en vértices. Nódulos pulmonares de naturaleza indeterminada.